Hallazgos:
Artefacto de movimiento cardíaco y respiratorio, que disminuye la calidad de la imagen. Árbol tráqueo bronquial principal permeable. Pulmones sin imágenes de condensación. Nódulo adyacente a la cisura menor de 4 mm (Imagen 135). No se identifica otros nódulos mayores de 4 mm. Superficies pleurales y pericardio sin alteraciones. Corazón de tamaño normal. Grandes vasos mediastínicos de calibre y trayecto conservados. Ateromatosis cálcica aórtica y de troncos supraaórticos. No se identifica linfonodos mediastínicos aumentados de tamaño. No se observa lesiones óseas traumáticas ni infiltrativas. Reservorio de quimioterapia en el plano subcutáneo del hemitórax derecho, con catéter con extremo distal en vena cava superior.

Impresión diagnóstica:
Pequeño nódulo paracisural derecho, de naturaleza indeterminada, pudiera corresponder a pequeño linfonodo intrapulmonar. Ateromatosis cálcica aórtica.